TC de tórax

Descripción de hallazgos:
Examen técnicamente adecuado, lográndose opacificación de arteria pulmonar, ramas lobares, segmentarias y subsegmentarias. No se observan defectos de llene sugerentes de trombos. El tronco de la arteria pulmonar es de calibre conservado, mide 20 mm. Resto de grandes vasos mediastínicos de calibre normal. La aorta ascendente mide 31 mm y la descendente 20 mm. Corazón de tamaño normal. Relación VI / VD mayor a 1. Pericardio sin alteraciones. Focos de condensación atelectásicos que comprometen segmentos basales del lóbulo inferior derecho y casi la totalidad del lóbulo inferior izquierdo. Derrame pleural laminar derecho y leve a moderado izquierdo. Linfonodo en ventana aortopulmonar levemente aumentado de tamaño, mide 11 mm de diámetro menor. Linfonodo axilar izquierdo de 11 mm. Estructura ósea de aspecto conservado. Sonda de alimentación avanzada al abdomen.

Impresión:
Examen negativo para tromboembolismo pulmonar. Condensaciones atelectásicas bilaterales. Derrame pleural bilateral mayor a izquierda. Linfonodo mediastínico y axilar izquierdo aumentado de tamaño.